Informe de TC de tórax

Hallazgos:
Examen técnicamente adecuado, con buena opacificación de la arteria pulmonar y sus ramas. No se observa defectos de llene en el árbol arterial pulmonar compatibles con trombos. Arteria pulmonar de calibre conservado, mide 29 mm. Relación VD/VI < 1. Cardiomegalia a expensas de aumento de tamaño de cavidades izquierdas, con aumento de grosor de las paredes del VI, sin cambios significativos. Leve derrame pericárdico, con densidad espontánea en el receso superior de aproximadamente 80 UH. Colección de densidad hemática parcialmente delimitada en el mediastino anterior derecho, que se extiende hasta el nivel del plano valvular aórtico y contacta el pericardio, la cual mide aproximadamente 12 x 5 cm en sus principales diámetros. Esta colección presenta algunas burbujas de gas en su espesor y ejerce leve efecto de masa, comprimiendo parcialmente al tronco venoso braquicefálico izquierdo en su aspecto proximal, En el segmento distal de la vena braquiocefálica derecha y en el origen de la vena yugular interna ipsilateral, se identifica un trombo lineal de aspecto reciente, proximal al punto de mayor estenosis descrito en tomografía previa. Las venas yugular y subclavia derechas, así como las venas principales izquierdas se encuentran permeables. Presencia de algunas colaterales venosas en la región pectoral derecha. Fragmento de catéter de aproximadamente 23 mm en el lumen de la vena cava superior. El resto de los grandes vasos mediastínicos son de trayecto y calibre normal. En la aorta descendente torácica distal se identifica flap de disección descrito previamente, de similares características. Ateromatosis aorto-coronaria y de vasos supraaórticos. Árbol traqueo-bronquial principal permeable No se observa adenopatías mediastínicas. Leve derrame pleural derecho y laminar izquierdo, sin cambios. Catéter yugular izquierdo cuyo extremo distal se ubica en la aurícula derecha. Discreto aumento de densidad del tejido adiposo de la región axilar derecha. Resto del examen, sin cambios significativos

Impresión diagnóstica:
Examen sin evidencias de tromboembolismo pulmonar. Colección en el mediastino anterior derecho, de aspecto hemático que comprime parcialmente el tronco venoso braquicefálico izquierdo. Trombosis venosa de aspecto agudo en el tronco braquiocefálico distal y origen del la vena yugular derecha. Leve derrame pericárdico, con contenido hemático. Disección de la aorta torácica descendente, sin cambios significativos. Dilatación de cavidades cardiacas izquierdas e hipertrofia ventricular izquierda. Derrame pleural bilateral leve. Fragmento de catéter en el lumen de la vena cava superior. Resto sin cambios.